TC de tórax
Hallazgos: No se observa la masa mediastínica izquierda. Moderado a severo neumotórax bilateral, que genera colapso de ambos campos pulmonares. En los segmentos visibles de parénquima pulmonar persisten nódulos pulmonares derechos descritos en examen previo, parcialmente visibles, con halo en vidrio esmerilado. No se identifican adenopatías mediastínicas. Grandes vasos mediastínicos de calibre normal. Clips quirúrgicos en mediastino. Corazón desplazado hacia izquierda. Leve derrame pericárdico. No se observa lesiones óseas evidentes. Reservorio de quimioterapia subcutáneo sobre pectoral derecho con extremo distal contactando la pared anterior de la aurícula derecha. Se observan 2 tubos de drenajes mediastínicos, 2 pleurales izquierdos y uno pleural derecho. Sonda enteral a nivel de esófago distal. Extenso enfisema subcutáneo de predominio a derecha.
Impresión diagnóstica: Moderado a severeo neumotórax bilateral con colapso pulmonar subyacente. Algunos pequeños nódulos pulmonares derechos con halo en vidrio esmerilado, estables con respecto a examen previo. Resto de estudio sin hallazgos nuevos que consignar.